Hallazgos: Árbol traqueo-bronquial principal permeable. Ascenso del hemidiafragma izquierdo. No se identifica focos de condensación ni nódulos sospechosos. Atelectasias subsegmentarias lingular, en el lóbulo medio y en bases pulmonares. Superficies pleurales y pericardio sin alteraciones. Corazón de tamaño normal. Grandes vasos mediastínicos de trayecto y calibre normales. Imágenes lineales hipodensas adosadas a la pared de los vasos, sin dilatación de éstos, en la rama lobar inferior derecha y en ramas segmentarias de los lóbulos superiores, compatibles con trombos antiguos. Leve dilatación de arterias bronquiales hasta 3,5 mm. No se observa linfonodos mediastínicos aumentados de tamaño. Espondilosis dorsal. No se identifica lesiones traumáticas ni infiltrativas evidentes en el esqueleto torácico.
Impresión diagnóstica: Signos de tromboembolismo pulmonar crónico bilateral.